Hallazgos: Tubo traqueal con su extremo distal a 12 mm. De la carina, Distal al cuff , en el aspecto posterior de la pared traqueal, hay solución de continuidad de la pared traqueal en una extensión cefalocaudal de aproximadamente 4 cm, con un ancho de 13 mm, con neumediastino y enfisema de las partes blandas cervicales y de la pared torácica secundarios. Foco de condensación del lóbulo inferior izquierdo con algunas áreas hipodensas en su interior. Derrame pleural leve bilateral. Corazón de tamaño normal. Superficies pericárdicas sin alteraciones. Ateromatosis cálcica de la aorta y las coronarias. Tiroides aumentada de tamaño con múltiples nódulos en su interior. Múltiples fracturas costales bilaterales. Sonda enteral por esófago torácico con extremo distal a nivel gástrico. Defecto de llene en la vena yugular derecha, que puede corresponder a trombosis o artefacto de flujo. Impresión: Compatible con lesión de la pared traqueal, neumomediastino y enfisema de las partes blandas cérvico torácica secundario. Derrame pleural bilateral de escasa cuantía. Foco de condensación del lóbulo inferior izquierdo. Imagen sospechosa de trombosis, o bien artefacto de flujo en vena yugular derecha, se sugiere evaluar dirigidamente con doppler.